TC de tórax
Hallazgos: Tráquea y bronquios principales permeables. Algunas secreciones en la tráquea y en el bronquio fuente izquierdo. El pulmón presenta varios nódulos de distribución aleatoria, periféricos, en todos los lóbulos, de márgenes mal definidos, todos en relación a estructuras vasculares, que han aumentado en número y tamaño, los mayores ubicados en el segmento basal posterior del lóbulo inferior izquierdo. No se observa condensaciones. Bandas parenquimatosas retractiles apicales pulmonares bilaterales, de aspecto secuelar. Presencia de colección líquida en relación a la articulación esternoclavicular derecha que se extiende por las partes blandas torácicas derechas anteriores hasta alcanzar el plano cutáneo y hacia posterior hasta el mediastino prevascular, la cual ha aumentado de tamaño y extensión respecto a estudio previo impresiona con varios lóculos y tiene un diámetro mayor en el plano axial de 68 mm. Las superficies articulares del esternón y de la clavícula derecha están irregulares, con pequeñas erosiones. Derrame pleural laminar derecho. Linfonodos de tamaño normal. Grandes vasos mediastínicos de calibre y trayecto normal. Corazón de tamaño normal. Pequeñas imágenes hipodensas en el hígado y una en el bazo. Linfonodos retrocrurales derechos y retroperitoneales aumentados de tamaño hasta 14 mm.
Impresión diagnóstica: Signos de artritis séptica esternoclavicular derecha, con aumento de tamaño de la colección asociada, según lo descrito. Nódulos pulmonares bilaterales, que pueden corresponder a embolias sépticas. Derrame pleural laminar derecho. Adenopatías retroperitoneales y retrocrurales derechas. Lesiones hipodensas hepáticas y esplénicas, que puede ser de origen infeccioso.